HALLAZGOS: Árbol tráqueo bronquial principal permeable. Pulmones hipoinsuflados. No observo imágenes de condensación. Ni nódulos sospechosos. Derrame pleural bilateral leve con atelectasia pasiva de los segmentos basales de ambos lóbulos inferiores. Superficies pleurales y pericardio sin alteraciones. Corazón de tamaño normal. Grandes vasos mediastínicos de trayecto y calibre conservado. No se observan linfonodos mediastínicos aumentados de tamaño. Esqueleto torácico con multiples lesiones osteolíticas que comprometen cuerpos vertebrales, arcos costales, esternón y escápulas.
IMPRESIÓN DIAGNÓSTICA: Lesiones osteoliticas en esqueleto torácico, de aspecto agresivo, que pueden corresponder a implantes de primario desconocido o mieloma. Derrame pleural bilateral con atelectasias pasivas de los segmentos basales inferiores.